Tomografía computada de tórax

Hallazgos:
Tráquea y bronquios principales permeables. Extensa condensación cavitada enel lóbulo superior izquierdo, asociada a varias otras imágenes cavitadas más pequeñas, presenta un pequeño nivel líquido en su interior, se acompaña de densidades micronodulares centrolobulillares, algunas con morfología "en árbol en brote" satélite, otras en la língula y en el segmento basal posterior del lóbulo inferior izquierdo. Esta lesión cavitada contacta la superficie pleural y se asocia a leve neumotórax izquierdo. No se observa derrame pleural. Grandes vasos mediastínicos de calibre conservado. Corazón de tamaño normal, sin derrame pericárdico. No se observa adenopatías. Pequeño linfonodo calcificado axilar izquierdo. Dilatación difusa del esófago, con contenido líquido de retención, concordante con antecedente de acalasia. Esqueleto torácico sin lesiones traumáticas o destructivas.

Impresión:
Extensa condensación cavitada del lóbulo superior izquierdo asociada a signos de bronquiolitis infecciosa izquierda y leve neumotórax izquierdo. Considerar entre diagnósticos posibles TBC.